Tomografía computada de tórax
Descripción de hallazgos: Árbol traqueo-bronquial principal permeable. Pulmones regularmente insuflados, sin imágenes de condensación. Fenómenos atelectásicos bibasales. Nódulos menores a 4 mm en los segmentos ápico posterior del LSI y apical del LSD. Opacidad nodular en vidrio esmerilado, que mide 5.6 mm, en el segmento apical del LSD. Superficies pleurales y pericardio sin alteraciones. Corazón de tamaño normal. Grandes vasos mediastínicos son de trayecto y calibre normales. El tronco de la arteria pulmonar mide 25 mm. Placas de ateroma aórticas. No se observan linfonodos mediastínicos aumentados de tamaño. Escoliosis de la columna dorsal baja de convexidad derecha, que determina deformidad de la caja torácica, asociado a cambios degenerativos multisegmentarios. No se observan lesiones óseas destructivas.
Impresión diagnóstica: Pequeños nódulos pulmonares en lóbulos superiores, de naturaleza indeterminadada. Ateromatosis de la aorta.